Informe de TC de tórax

Hallazgos:
Traquea y bronquios principales permeables y de calibre normal. No se observa dilatación bronquial. No se observan focos de condensación ni nódulos pulmonares. Superficies pleurales normales. El material denso que impresionaba estar ubicado en el árbol bronquial en la radiografía corresponde a material de embolización en el árbol arterial, visible en ambos lados, mayor a izquierda. Superficies pleurales normales. Grandes vasos de configuración y calibre normal. No se observa linfonodos hiliares o mediastínicos aumentados de tamaño.

Impresión diagnóstica:
Examen sin hallazgos sugerentes de bronquiectasias. Material de embolización en el territorio vascular pulmonar.